Informe de TC de tórax
Hallazgos: Aorta descendente presenta un calibre de 34 mm, sin cambios. Endoprótesis aórtica que se extiende desde el cayado aórtico hasta el nivel del ostium de la vena pulmonar inferior izquierda, permeable, sin evidencias de fugas. El aneurisma trombosado a nivel del arco aórtico no presenta variaciones significativas con respecto a estudio previo, mide hasta 91 mm de diámetro mayor. El origen de la arteria subclavia y carótida izquierdas se encuentran ocluidos, con representación de sus segmentos distales a través de Bypass y colaterales . El origen del tronco braquiocefálico está permeable. La aorta torácica presenta trayecto tortuoso con placas marginales hipodensas irregulares, parcialmente calcificadas. Persiste la acodadura de su tercio distal de aproximadamente 9 mm, con una leve dilatación post estenótica. No hay evidencias de hematomas ni disección. Tronco celíaco, arterias mesentéricas superior e inferior y renales permeables. La arteria renal izquierda, en su tercio medio, presenta aspecto arrosariado compatible con displasia fibromuscular sin determinar estenosis significativa, sin cambios. Superficies pleurales y pericardio sin alteraciones. Corazón de tamaño normal. No se observa linfonodos mediastínicos mayores de 10 mm. Vía aérea principal permeable. Han aparecido escasos nódulos en vidrio esmerilado centrolobulillares en segmento apical del lóbulo superior derecho. No se observan nódulos pulmonares sospechosos. Nódulo hipodenso de 13 mm en el lóbulo tiroideo derecho, no visible en estudio previo. Quiste hepático, quiste de la cola del páncreas, renales bilaterales y adenoma suprarrenal izquierdo sin cambios.
Impresión: Control de endoprótesis de aorta torácica, sin evidencias de fuga activa ni variación de tamaño significativa con respecto a estudio previo. Área de estenosis en relación a acodadura de la aorta torácica distal, sin cambios. Oclusión del origen de las arterias carótida y subclavia izquierda sin variaciones. Displasia fibromuscular de arteria renal izquierda. Ateromatosis aórtica. Nódulos centrolobulillares en vidrio esmerilado apicales derechos, no visibles en estudio previo, posiblemente en contexto de compromiso inflamatorio de la vía aérea distal. Resto del estudio sin cambios.